INFORME DE TC DE TÓRAX
HALLAZGOS: Tráquea y bronquios principales permeables y de calibre normal. Pulmones regularmente insuflados. En ambos campos pulmonares se visualizan opacidades en vidrio esmerilado de distribución parcheada asociada a engrosamiento reticular intralobulillar, alteraciones que son más destacadas en la región media y superiores de ambos pulmones. No se observan nódulos pulmonares. Leve derrame pleural bilateral asociado a condensación subpleural. Grandes vasos de configuración y calibre conservado. Ateromatosis aórtica. Corazón de tamaño normal. Linfonodos mediastínicos levemente aumentados de tamaño, el mayor de ellos paratraqueal derecho de 1,2 cm. Vía venosa cercana a la vena cava superior. Cambios degenerativos de columna dorsal. Glándulas suprarrenales normales.
IMPRESIÓN: Las opacidades pulmonares visualizadas son compatibles con distress respiratorio. Leve derrame pleural bilateral. Ateromatosis aórtica. Adenopatías mediastínicas probablemente reactivas.